Tomografía computada de tórax
Hallazgos: Árbol traqueo-bronquial principal permeable. Pulmones adecuadamente insuflados. Nódulo pulmonar poligonal periférico, de 5 mm. en segmento basal antero medial del lóbulo inferior zquierdo, con aspecto de linfonodo intrapulmonar. Corazón de tamaño normal. Grandes vasos mediastínicos de trayecto y calibre normales. No se observan linfonodos mediastínicos aumentados de tamaño. Esqueleto torácico sin lesiones.
Impresión diagnóstica: Nódulo pulmonar izquierdo, de naturaleza indeterminada, posiblemente linfonodo intrapulmonar.